HALLAZGOS: Pequeño defecto de llene hipodenso excéntrico, en una rama arterial segmentaria basal posterior derecha, sugerente de una trombosis crónica. Se asocia a la presencia de un foco de condensación periférico en cuña que puede corresponer a una zona de infarto pulmonar. Silueta cardiaca aumentada de tamaño. Tronco de la arteria pulmonar de 28 mm de diámetro. Relación VD/VI menor a 1. Ambos valores en rango normal. Aorta torácica y sus ramas principales son de calibre normal, permeables. Aorta y vasos coronarios, con múltiples placas ateromatosas calcificadas. Trombosis parcial de la vena braquio cefálica izquierda, y trombosis total de la vena braquio cefálica derecha en su desembocadura en la cava superior, la cual se observa también trombosada. La vena cava superior desde la llegada de la vena ácigos, hasta su desembocadura en la aurícula derecha se obesrva permeable. Vena ágicos dilatada, actuando como colateral de drenaje de la cava superior trombosada. Se observa un catéter venoso central ingresando vía yugular izquierda, con su extremo distal en la vena hemiácigos izquierda. Bandas atelecltásicas bibasales. Leve derrame pleural derecho. Arbol traqueo bonquial permeable. Múltiples adenopatías paratraqueales inferiores, de aspecto inespecífico. Como hallazgo se observa una masa multiquística, con varias calcificaciones en la cola y parte del cuerpo del páncreas.
IMPRESIÓN: Trombosis de ambas venas braquiocefálicas y de la vena cava superior por encima de la desembocadura de la vena acigos. Catéter venoso central de hemodiálisis con extremo en vena hemiácigos izquierda. Pequeña imagen hipodensa sugerente de un tromboembolismo pulmonar crónico segmentario basal derecho, asociado a imagen compatible con pequeño infarto pulmonar. Extensa ateromatosis cálcica de aorta y coronarias. Leve derrame pleural derecho. El hallazgo descrito en páncreas, es sugerente de una neoplasia quística, considerar como diagnóstico diferencial un cistoadenoma seroso.